Informe de TC de tórax
Descripción de hallazgos: Traquea y bronquios principales de calibre normal, permeables. Existe una configuración variante del árbol bronquial derecho, con emergencia más caudal a lo habitual del bronquio del lóbulo superior. Desde el bronquio intermedio nace un bronquio que termina en un fondo de saco ciego (posiblemente del segmento superior del lóbulo inferior). No se observa bronquio del lóbulo medio. Los bronquios de ambos lóbulos superiores así como sus ramas segmentarias presentan dilataciones varicosas difusas, sin contenido en su interior. Tenues opacidades en vidrio esmerilado, de predominio peribroncovascular en lóbulo medio. Nódulo pulmonar de 10 mm, con densidad en vidrio esmerilado de contornos espiculados en el segmento basal posterior del LID, aplanado. En ambos pulmones se observan pequeños nódulos menores de 3 mm no calcificados. No se observa derrame pleural o neumotórax. Corazón de tamaño normal. Adenopatía paratraqueal derecha de 11 mm. Adenopatía de 9 mm en mediastino superior, adyacente al tronco braquio cefálico derecho.
Impresión: Nódulo pulmonar izquierdo aplanado lo que sugiere benignidad, sin embargo por su contorno espiculado, se sugiere controlar Adenopatías mediastínicas. Nodulos pulmonares de naturaleza indeterminada bilaterales. Dilataciones varicosas bronquiales segmentarias de predominio central, compatibles con ABPA.